Hallazgos:
Tráquea y bronquios centrales permeables, sin lesiones endoluminales. Fenómenos hipo ventilatorios y atelectasias planas en ambas bases pulmonares. En el segmento ápico posterior del lóbulo superior izquierdo (imagen 59) persiste un nódulo de 3 mm que no ha variado al comparar con estudio previo. No se han hecho evidentes otros nódulos pulmonares. No observo áreas de condensación, ni evidencia de enfermedad intersticial. En el mediastino en la aorta y la arteria son de calibre normal. Corazón de tamaño normal. No hay adenopatías hiliares mediastínicas ni supra claviculares.

Impresión:
Pequeño nódulo pulmonar del lóbulo superior izquierdo, estable.